Informe de TC de tórax

Hallazgos:
Árbol traqueo-bronquial principal permeable. No se observa imágenes de condensación. Nódulo sólido subpleural de 4 mm en el segmento lateral del LM (imagen 162), posiblemente corresponder a un linfonodo intrapulmonar, sin cambios. Pequeño nódulo pulmonar de 2 mm, en el segmento superior del lóbulo inferior derecho (imagen 160), sin cambios. No han aparecido nuevos nódulos pulmonares. Superficies pleurales y pericardio sin alteraciones. Corazón de tamaño normal. Grandes vasos mediastínicos de trayecto y calibre normales. No se observan linfonodos mediastínicos aumentados de tamaño. Esqueleto torácico sin lesiones traumáticas ni infiltrativas. Cambios degenerativos de columna dorsal.

Impresión:
Examen sin evidencias de diseminación de primario conocido. Nódulos pulmonares sin cambios.